HALLAZGOS: Examen técnicamente adecuado, con suficiente atenuación del contraste a nivel del tronco de la arteria pulmonar. No se observan defectos de llene en ramas principales o segmentarias de la arteria pulmonar. El tronco de la arteria pulmonar mide 19 mm. Venas yugular, subclavia distal y tronco venoso braquiocefálico a izquierda marcadamente disminuidos de calibre. Corazón de tamaño normal. Relación de VD/VI es menor a 1. No se observan linfonodos mediastínicos mayores a 10 mm. Superficies pleurales y pericárdicas sin alteraciones. Vía aérea principal permeable. No se observan imágenes de condensación ni nódulos pulmonares sospechosos. Esqueleto torácico sin lesiones destructivas. Osteopenia difusa.
IMPRESIÓN: Examen sin evidencias de tromboembolia pulmonar. Signos trombosis venosa crónica yugular, subclavia y braquiocefálica izquierdas.